Informe de TC de tórax

Descripción de hallazgos:
Condensación con componente atelectásico de segmentos basales de los lóbulos inferiores. Pequeño nódulo de 3 mm en el segmento lateral del lóbulo medio. Derrame pleural laminar bilateral. Arbol traqueo bronquial permeable. Corazón de tamaño normal, sin derrame pericárdico. Aorta torácica, tronco supraaórticos y arteria pulmonar y sus ramas principales de calibre normal, permeables. No se observa linfonodos mediastínicos mayores de 10 mm. Escaso neumomediastino

Impresión:
Derrame pleural laminar bilateral con condensación parcial de ambos lóbulos inferiores. Pequeño nódulo pulmonar del lóbulo medio, de naturaleza indeterminada. Neumomediastino